Descripción de hallazgos: Cámaras cardiacas de tamaño conservado, con relación VD/VI < 1. Aorta con calcificaciones en sus paredes, de calibre normal en todos sus segmentos. No se observa flap de disección, hematoma intramural ni cambios inflamatorios perivasculares. Arteria pulmonar de calibre normal. No se observa defectos de llene en el árbol arterial pulmonar compatibles con trombos. Orígenes de los troncos supraaórticos permeables y de calibre normal. Orígenes de las arterias coronarias permeables. Superficie pleural y pericárdica sin alteraciones, sin derrame. Árbol traqueo-bronquial permeable. Nódulo en vidrio esmerilado de 6 mm en el segmento basal lateral del lóbulo inferior derecho (Imagen 250). Nódulo solido de 2 mm en el segmento apical del lóbulo superior derecho (Imagen 86). No se observa imágenes de condensación. No se observa linfonodos mediastínicos aumentados de tamaño. Esqueleto óseo sin lesiones infiltrativas. Leve disminución de altura de la plataforma superior del cuerpo vertebral T4. Nódulo tiroideo izquierdo heterogéneo de 24 mm y pequeños nódulos hipodensos a derecha. Pequeña hernia hiatal por deslizamiento.
Impresión: Ateroesclerosis cálcica de aorta. Pequeños nódulos pulmonares derechos de naturaleza indeterminada. Nódulos tiroideos. Pequeña hernia hiatal.